Tomografía computada de tórax
Hallazgos: Árbol tráqueo-bronquial principal permeable. Grandes vasos mediastínicos de trayecto y calibre normal. Pulmones hipoinsuflados. Áreas de enfisema paraseptal y centrolobulillar bilateral, mayor hacia los lóbulos superiores y tenues opacidades en vidrio esmerilado hacia la periferia de lóbulos superiores. Calcificaciones parenquimatosas basales posteriores bilateral. Derrame pleural bilateral leve asociado a atelectasias pasivas de los segmentos dependientes. Linfonodos paratraqueales derechos, en ventana aorto pulmonar, retrocrural derecho, de aspecto reactivo. Corazón de tamaño en límite normal superior. Clips quirúrgicos de cirugía de revascularización coronaria. Alambres de cerclaje esternal, sin complicación actual. Ateromatosis calcica del callado áortico, aorta descendente y arterias coronarias.
Impresión: Derrame pleural bilateral. Enfisema de predominio paraseptal bilateral, mayor hacia los lóbulos superiores. Calcificaciones parenquimatosas basales posteriores relacionadas con fibrosis de estos segmentos. Aterosclerosis aortica y coronarias